Informe de TC de tórax

Descripción de hallazgos:
Vía aérea central permeable. Focos parcheados de vidrio esmerilado de distribución predominantemente periférica y, en menor grado, peribroncovascular y perilobulillares, algunos asociados a tenue retículo, que determinan leve retracción de las cisuras y dilatación bronquial. Comprometen todos los lóbulos pulmonares, aproximadamente un 50% del volumen parenquimatoso. Leve enfisema centroacinar. No se observa nódulos sospechosos. Nódulo pericisural derecho de 6 mm (imagen 176) con características de linfonodo intrapulmonar. Otros calcificados pequeños bilaterales benignos. Superficies pleurales sin alteraciones. Corazón de tamaño normal. Pericardio fino. Grandes vasos mediastínicos de trayecto y calibre normal. Placas calcificadas parietales aórticas y supraaórticas. No se observa adenopatías mediastínicas. Disminución de la densidad hepática. No se identifica lesiones óseas de aspecto agresivo.

Impresión diagnóstica:
Hallazgos pulmonares altamente sugerentes de neumonía por COVID-19, con algunos signos de organización. Leve enfisema pulmonar. Ateromatosis aórtica y supraaórtica. Esteatosis hepática.